Tomografía computada de tórax
Descripción de hallazgos: Adecuado contraste de la arteria pulmonar y sus ramas. No se observa defectos de llene sugerentes de trombos. Tronco arterial pulmonar de calibre normal. Corazón de tamaño normal, no se observa derrame pericárdico. Calcificación del anillo mitral. Aorta torácica de calibre normal, con escasas calcificaciones parietales. No se observa adenopatías. Moderado derrame pleural izquierdo, sin signos de loculación, con densidad de agua. Derrame pleural laminar derecho. Atelectasia completa del lóbulo inferior izquierdo y parcial de los lóbulos inferior derecho y superior izquierdo. No se observa nódulos pulmonares de carácter sospechoso. Mínimo neumomediastino anteroinferior, en contexto postquirúrgico. No se observa lesiones óseas destructivas. Acuñamiento anterior de los cuerpos vertebrales T11 y T12.
Impresión: Sin evidencias de tromboembolismo pulmonar. Moderado derrame pleural izquierdo y laminar derecho. Atelectasia del lóbulo inferior izquierdo. Leve ateromatosis aórtica. Acuñamiento de cuerpos vertebrales dorsales inferiores.